TC DE TÓRAX
HALLAZGOS: Árbol traqueo-bronquial principal permeable. Sin imágenes de condensación. Pequeño nódulo pulmonar en el segmento lateral del lóbulo medio (imagen 222) de 5 mm. Superficies pleurales y pericardio sin alteraciones. Corazón de tamaño normal. Grandes vasos mediastínicos de trayecto y calibre normales. Placas de ateroma parcialmente calcificadas aórticas y en troncos supraaórticos. No se observa linfonodos mediastínicos aumentados de tamaño. Esqueleto torácico sin lesiones traumáticas ni infiltrativas evidentes. Nódulo hipodenso tiroideo izquierdo de 18 mm.
IMPRESIÓN: Pequeño nódulo pulmonar del lóbulo medio, inespecífico. Ateromatosis aórtica. Nódulo tiroideo izquierdo.